TOMOGRAFÍA COMPUTADA DE TÓRAX

DESCRIPCIÓN DE HALLAZGOS:
Vía aérea principal permeable. No se observa focos de condensación. Engrosamiento septal liso pulmonar bilateral de predominio basal y a derecha. Nódulo pulmonar sólido de 5 mm en el segmento basal posterior del lóbulo inferior derecho (imagen 190). Algunos nódulos cisurales y subpleurales bilaterales, con aspecto linfonodos intrapulmonares. Grandes vasos mediastínicos permeables y de calibre normal. Corazón de tamaño normal, no se observa derrame pericárdico. Linfonodos mediastínicos normales. Linfonodos hiliares de hasta 7 mm y supraclaviculares izquierdos de morfología redondeada, de hasta 7 mm. Cambios quirúrgicos de mastectomía izquierda. Superficie pleural lisa, sin derrame. Reservorio de quimioterapia subcutáneo pectoral derecho, con extremo de catéter en vena cava superior. Nódulo subcutáneo superficial de 9 mm, con densidad líquido, en la pared del hipocondrio derecho, de aspecto quístico. Extenso compromiso osteolítico del esqueleto axial, sin signos de fractura reciente.

IMPRESIÓN DIAGNÓSTICA:
Engrosamiento septal pulmonar bilateral que pudiera corresponder a linfangitis. Compromiso osteolítico difuso de aspecto secundario. Pequeño nódulo pulmonar del lóbulo inferior derecho, de naturaleza indeterminada. Pequeñas adenopatías supraclaviculares izquierdas, inespecíficas.